TC de tórax

Hallazgos:
Árbol traqueo-bronquial principal permeable. Pulmones sin imágenes de condensación. Sutura parenquimatosa pulmonar en la periferia del lóbulo inferior derecho. Persisten sin cambios significativos las áreas de reticulo subpleural, con predominio basal asociado a bronquioectasias y bronquiolectasias por tracción. No se identifica panal. Superficie pleural y pericardio sin alteraciones. Corazón de tamaño normal. Grandes vasos mediastínicos calibre normales. Adenopatías paratraqueal derecha de 12 mm, sin cambios. No se observa lesiones óseas traumáticas ni destructivas. Espondilosis dorsal multisegmentaria.

Impresión:
Estabilidad de su enfermedad pulmonar intersticial.